INFORME DE TC DE TÓRAX

HALLAZGOS:
En el mediastino y las regiones hiliares no se observan linfonodos aumentados de tamaño. Grandes vasos de configuración y calibre conservado. Corazón de tamaño normal. Esófago con contenido líquido en su interior, de pared fina. Traquea y bronquios principales permeables. En el parénquima pulmonar no se observan focos de condensación ni signos de una enfermedad intersticial. Adyacente a la cisura menor se observan dos pequeños nódulos de 2-3 mm. Un pequeño nódulo periférico se observa en el segmento posterior del lóbulo superior derecho de 2 mm. Nódulo en vidrio esmerilado de 6 mm en el segmento posterior del lóbulo inferior izquierdo. Pequeño nódulo de 3 mm en el segmento lateral del lóbulo inferior izquierdo. Superficies pleurales normales. En el lóbulo tiroideo izquierdo-istmo se observa una formación nodular hipodensa de 1.7 cm.

IMPRESIÓN:
Examen sin hallazgos que sugieran un síndrome linfoproliferativo con compromiso torácico. Pequeños nódulos pulmonares de aspecto tomográfico indeterminado. Se sugiere controlar en especial el nódulo en vidrio esmerilado visible en el lóbulo inferior izquierdo.